Informe de TC de tórax

Hallazgos:
Árbol traqueo bronquial principal permeable. Campos pulmonares regularmente insuflados. No se observan imágenes de condensación. Se observa nódulo de 4 mm adyacente a la pleura en el segmento bvasal lateral del lóbulo inferior izquierdo. Imágenes aisladas de enfisema centrolobulillar y formación quística de 18 mm de diametro en el segmento basal posterior del lobulo inferior derecho. Algunos linfonodos mediastínicos menores de 10 mm en ubicación petraqueal, subcarinal, prevasculares y paracardíacos. Silueta cardíaca de tamaño normal. Calcificación de las arterias coronarias. Aorta torácica y grandes vasos mediastínicos de trayecto conservado. Calcificaciones parietales aórticas. Esófago dilatado. Hernia hiatal por deslizamiento.

Impresión:
Nódulo pulmonar del lóbulo inferior izquierdo de naturaleza indeterminada. Ateromatosis cálcica aórtica y coronaria. Hernia hiatal.